Tomografía computada de tórax

Hallazgos:
Traquea y bronquios principales de calibre conservado y permeables Aorta y vasos supraaórticos de calibre conservado y permeables. Extenso foco de condensación cavitado pulmonar izquierdo comprometiendo parte del segmento ápicoposterior y lingular del lóbulo superior y segmento anteromedial del lóbulo inferior. En el segmento lingular y anteromedial presenta un centro de densidad liquida con pequeñas burbujas de gas, de 47 mm de diámetro mayor, de bordes bien definidos, con una pared que impresiona realzar con la administración de contraste. Cavidades cardiacas de tamaño normal Aumento del numero de linfonodos paratraqueales y aorto pulmonares. Escasa cantidad de derrame pleural izquierdo

Impresión:
Hallazgos compatibles con Neumonia abscedada.